Tomografía computada de tórax

Hallazgos:
Vía aérea principal permeable. No se observa imágenes de condensación. Nódulos pulmonares bilaterales, el mayor de 5 mm en el segmento basal anteromedial del lóbulo inferior izquierdo, que no han variado significativamente de tamaño respecto a examen previo. Leve enfisema centrolobulillar bilateral, estable. No se observa derrame pleural. Grandes vasos mediastínicos de calibre conservado. Corazón de tamaño normal. Linfonodos mediastínicos de tamaño normal. Pequeñas imágenes escleróticas en cabeza humeral izquierda, 7mo arco costal derecho, apófisis espinosa de T2 y cuerpo vertebral T8, ya visibles en exámenes previos.

Impresión:
Nódulos pulmonares bilaterales, estables en tamaño. Leve enfisema pulmonar. Lesiones óseas escleróticas inespecíficas, estables.